TC de tórax

Hallazgos:
La arteria pulmonar y sus ramas presentan adecuada opacificación tras la administración de medio de contraste. Múltiples defectos de llenado compatibles con trombos que comprometen el territorio de la arteria pulmonar derecha y todas sus ramas hacia distal, así como las ramas segmentarias de lóbulo superior e inferior izquierdo asociados a dilatación del territorio vascular involucrado. El tronco de la arteria pulmonar mide 40 mm de diámetro. La relación ventrículo derecho-izquierdo es mayor a uno. Corazón aumentado de tamaño. No se observa derrame pericárdico. No se identifican linfonodos mediastínicos mayores de 10 mm de diámetro. Algunas bandas atelectásicas en ambos campos pulmonares, mayores a izquierda. No se identifican focos de condensación ni neumotórax en este examen. Mínimo derrame pleural a izquierda.

Impresión:
TEP agudo de la arteria pulmonar derecha hacia distal y de las ramas lobares izquierdas hacia distal. Signos de hipertensión pulmonar. Minimo derrame pleural izquierdo.